INFORME DE TC DE TÓRAX
HALLAZGOS: Severa escoliosis dorsolumbar de curvatura derecha, con rotación de cuerpos vertebrales que determina acentuada deformidad del tórax con desviación de las estructuras mediastínicas. Tráquea y bronquios principales permeables. Condensación-atelectasia basal derecha que compromete completamente el lóbulo inferior. No se identifican nódulos pulmonares mayores de 5 mm. Leve derrame pleural derecho. Dilatación del tronco arterioso pulmonar, mide 32 mm. Resto de vasos mediastínicos de calibre normal. Corazón de tamaño normal. Pericardio sin alteraciones. Linfonodo paratraqueal superior derecho de hasta 11 mm, inespecífico. No se observan lesiones óseas de aspecto agresivo. Fusión de los elementos posteriores vertebrales dorsales. Litiasis renal como hallazgo incidental.
IMPRESIÓN: Severa escoliosis dorsolumbar de convexidad derecha, determina gran deformidad del tórax. Condensación-atelectasia basal derecha, que puede corresponder a un foco neumónico. Se acompaña de leve derrame pleural ipsilateral. Signos de hipertensión pulmonar.